Informe de TC de tórax

Descripción de hallazgos:
Vía aérea principal permeable. Algunas bronquiectasias cilíndricas bibasales. No se observa nódulos sospechosos. Pequeño foco de relleno alveolar en el segmento basal posterior del lóbulo inferior derecho. Atelectasia en banda cicatricial con pequeñas calcificaciones en el ápice pulmonar izquierdo y bandas atelectásicas bibasales de aspecto crónico. No se observa derrame pleural. Gran nódulo tiroideo derecho de aproximadamente 42 mm, que desplaza y comprime la tráquea. Grandes vasos mediastínicos de calibre normal. Calcificaciones parietales aórticas en troncos supraaórticos. Corazón con aumento de tamaño de la aurícula izquierda. Extensas calcificaciones en el anillo mitral y en arterias coronarias. No se observa derrame pericárdico. Linfonodos mediastínicos de tamaño normal, varios calcificados. Gran hernia hiatal por deslizamiento, con fondo y parte del cuerpo gástrico ascendido al tórax. Secuelas de fracturas costales anteriores derechas, en algunas se observa pequeños rasgos de fractura no desplazados de aspecto reciente, el más evidente en el segundo arco.

Impresión:
Pequeño foco de relleno alveolar basal derecho. Atelectasias bilaterales. Gran hernia hiatal. Ateromatosis aortocoronaria. Signos de valvulopatía mitral. Fracturas costales derechas no desplazadas. Nódulo tiroideo derecho.